TC de tórax

Hallazgos:
Examen técnicamente adecuado, con buena opacificación de la arteria aorta. Porción sinusal y aorta ascendente, de calibre y trayecto conservados. Arterias coronarias con tenues calcificaciones parietales. Arco aórtico y troncos supraaórticos de calibre y trayecto conservados. Como variante anatómica existe un origen común del tronco braquiocefálico y de la arteria carótida izquierda. Se identifica inicio de flap de disección aórtica inmediatamente distal al ostium de la arteria subclavia izquierda, extendiéndose hacia distal hasta la arteria iliaca común izquierda, con parcial permeabilidad del lumen falso. Placas de ateromas calcificados parietales excéntricos en el lumen verdadero. El tronco celiaco, las arterias mesentéricas superior e inferior y las arterias renales nacen desde el lumen verdadero y se aprecian permeables. Arteria iliaca común derecha permeable, sin compromiso de disección. Arterias renales permeables, de calibre conservado, sin áreas de estenosis. No se observan formaciones aneurismáticas. Venas hepáticas, porta, esplénica y mesentéricas permeables. Vena cava, venas iliacas comunes, iliacas internas e iliacas externas permeables, de calibre y trayecto normales. Arteria pulmonar de calibre normal, sin defectos de llenes evidentes. No se observan linfonodos mediastínicos aumentados de tamaño. Superficies pleurales y pericardio sin alteraciones. Árbol traqueo-bronquial principal permeable. Pulmones adecuadamente insuflados, sin imágenes de condensación ni nódulos. Hígado de forma, tamaño y densidad normales, sin lesiones focales. Vía biliar fina. Vesícula biliar parcialmente distendida. Páncreas, bazo, riñones y glándulas suprarrenales de forma y tamaño normales. No se observa nefrolitiasis ni hidronefrosis. Vejiga parcialmente distendida, de pared fina, con contenido homogéneo. Próstata de tamaño normal. Estómago parcialmente distendido. Intestino delgado y colon de calibre y trayecto conservados. No se observa líquido libre ni linfonodos mayores a 10 mm. Porciones visibles del esqueleto sin lesiones traumáticas ni destructivas.

Impresión:
Disección aórtica Stanford B, con desde aorta descendente hasta arteria iliaca común izquierda. Ateromatosis aórtica calcificada. Nota: Se notifica a médico de urgencias Dr. [NOMBRE] de diagnóstico de Disección Aórtica.